Tomografía computada de tórax

Hallazgos:
Examen técnicamente adecuado, con buena opacificación de la arteria pulmonar y sus ramas. No se identifican defectos de llene en el árbol arterial pulmonar que sean compatibles con trombos. El tronco de la arteria pulmonar mide 25 mm de diámetro. Corazón de tamaño normal, sin signos de sobrecarga derecha. No se observa derrame pericárdico. Calcificaciones coronarias. Restantes grandes vasos mediastínicos de trayecto calibre habitual. Ateromatosis aórtica. No se observan linfonodos mediastínicos aumentados de tamaño. Árbol traqueobronquial principal permeable, con secreciones en el tercio medio de la tráquea, sin ocluirla e impactaciones mucosas bronquiales bilaterales subsegmentarias. Múltiples bronquiectasias que predominan en ambos lóbulos superiores. Opacidades nodulares en vidrio esmerilado y otros nódulos sólidos y sub sólidos, que determinan imágenes en árbol en brote, que comprometen todos los lóbulos pulmonares en forma bilateral, con mayor compromiso de ambos lóbulos superiores. Opacidades en vidrio esmerilado parcheadas en lóbulo medio, en los segmentos anteriores de ambos lóbulos superiores y en el segmento basal lateral del lóbulo inferior derecho. No se observa derrame pleural. Cambios degenerativos de la columna cervical baja y dorsal alta - media. Fractura costal antigua del séptimo y octavo arco costal derecho. Ginecomastia bilateral. En las porciones visibles del abdomen se identifican signos de daño hepático crónico, con una lesión focal de 16 mm en el segmento IV, circulación colateral y ascitis.

Impresión:
Examen sin evidencia de tromboembolismo pulmonar. Múltiples opacidades nodulillares bilaterales, sugerentes de un proceso inflamatorio - Infeccioso con signos de diseminación endobronquial. Dadas sus características asociadas, considerar dentro de los diagnósticos diferenciales infección por micobacterium tuberculosis o micobacterias no tuberculosas. Bronquiectasias bilaterales, de predominio apical. Ateromatosis aortocoronaria. Fracturas costales derechas, de aspecto antiguo. Ginecomastia bilateral. Daño hepático crónico asociado a circulación colateral. Lesión focal hepática, de naturaleza indeterminada. Ascitis.